Informe de TC de tórax
Hallazgos: Adecuado contraste de arteria pulmonar y ramas principales. No se observa defectos de llene sugerente de trombos, hay material denso acupando angunas ramas subsegmentarias del LSD, LM y LID. El tronco de la arteria pulmonar es de calibre normal, mide aproximadamente 23 mm. Corazón de tamaño conservado, con una relación VD-VI menor a 1. Cuerpo extraño de alta densidad de morfología irregular en el lumen del ventrículo derecho, a nivel del aparato subvalvular tricúspideo, no evidente en TC previa. Aorta torácica permeable y de calibre normal, con algunas placas de ateroma parcialmente calcificadas en el arco. Material denso lineal en el lumen de la vena acigos. Linfonodos mediastínicos de tamaño normal. Linfonodos hiliares de hasta 7 mm. Vía aérea principal permeable. Leve derrame pleural izquierdo asociado a atelectasia parcial del lóbulo inferior ipsilateral. No se observan focos de condensación. Focos de engrosamiento pleural nodulares calcificados en el lóbulo superior derecho. Material de artrodesis y cemento en columna toraco-lumbar.
Impresión: Examen sin evidencias de tromboembolismo pulmonar. Signos de embolia de material cementante a la vena acigos, ventrículo derecho y pequeñas ramas de la arteria pulmonar. Leve derrame pleural izquierdo asociado a atelectasia parcial del lóbulo inferior. Ateromatosis cálcica aórtica. Focos de engrosamiento pleural parcialmente calcificados derechos, inespecíficos.